Tomografía computada de tórax
Hallazgos: Árbol traqueo-bronquial principal permeable. Grandes vasos mediastínicos de calibre normal. Como variante anatómica se observa vena cava izquierda persistente, desembocando en seno coronario. Pulmones bien insuflados, sin imágenes de condensación. Pequeños nódulos sólidos de 3 y 5 mm. en língula. No se observa derrame pleural. No se observa linfonodos mediastínicos aumentados de tamaño. Corazón de tamaño normal. Leve aumento de tamaño de la glandula tiroidea,
Impresión diagnóstica: Pequeños nódulos pulmonares de naturaleza indeterminada.